Hallazgos:
Aorta toráxica bien contrastada , sin defecto de llenado. Mide 28mm en porción ascendente y 22mm en porción descendente. Troncos supraaórticos de características normales. Arteria pulmonar a nivel de la bifurcación de calibre normal . Mide 24mm de diámetro. No se observan defectos de llenado sugerentes de trombos. Cámaras cardiacas de tamaño normal, sin desviación de septo y con relación VD/VI menor a 1. Árbol tráqueo-bronquial principal permeable. Pulmones bien insuflados, sin imágenes de condensación ni nódulos. No se observa derrame pleural. No se observa linfonodos mediastínicos aumentados de tamaño. HALLAZGOS ABDOMEN : Aorta abdominal, arterias iliacas comunes permeables, de calibre conservado. Tronco celiaco, arteria mesentérica superior e inferior permeables, sin áreas de estenosis. Arterias renales permeables, de calibre conservado, sin áreas de estenosis. Útero de forma y tamaño normales. Presenta DIU en su interior. Nódulos miometriales de hasta 11mm, bien definidos compatibles con miomas. No se evidencia masas anexiales.

Impresión:
Estudio angiográfico por tomografía computada sin hallazgos de significado patológico. Miomatosis uterina.